INFORME DE TC DE TÓRAX
DESCRIPCIÓN DE HALLAZGOS: Vía aérea principal permeable, con tubo endotraqueal con extremo distal a 22 mm de la carina y pequeñas impactaciones mucosas no obstructivas en bronquios principales e intermedio. Condensación y atelectasia del los lóbulos inferiores y del segmento lingular inferior. Opacidad alveolar en banda periférica en el lóbulo superior izquierdo de aproximadamente 13 mm de espesor. Enfisema paraseptal sustancial. No se observa nódulos. Superficies pleurales y pericardio sin alteraciones. Corazón de tamaño aumentado. Marcapasos biventricular, con electrodos cuyos extremos distales se encuentran en los ventrículos derecho e izquierdo y en atrio derecho. Grandes vasos mediastínicos con ateromatosis aortocoronaria y de vasos supraaórticos. El tronco de la arteria pulmonar mide 32 mm. No se observa adenopatías. Esqueleto torácico sin lesiones infiltrativas ni traumáticas evidentes
IMPRESIÓN: Condensación y atelectasia de língula y lóbulos inferiores. Enfisema pulmonar. Cardiomegalia. Ateromatosis aortocoronaria y de vasos supraaórticos. Opacidad parenquimatosa en banda del lóbulo superior izquierdo. Dilatación de la arteria pulmonar.